INFORME DE TC DE TÓRAX

DESCRIPCIÓN DE HALLAZGOS:
Se obtuvo una representación adecuada del tronco y las ramas de la arteria pulmonar, moderado artefacto de movimiento respiratorio. El tronco de la arteria pulmonar es de calibre normal, alcanzando 2,8 cm. Se observa adecuada permeabilidad hasta el nivel segmentario. En el parénquima pulmonar se ve signos de una lobectomía superior derecha, hay leve enfisema de distribución preferente centro lobulillar y predominio en lóbulo superiores. Bandas atelectásicas en ambos lóbulos inferiores. No observo nódulos ni masas pulmonares. Derrame pleural izquierdo de leve cuantía. Corazón aumentado globalmente de tamaño. No observo alteraciones del pericardio. Aorta torácica elongada, con calcificaciones parietales. Elementos de osteosíntesis vertebrales en el segmento dorsal bajo. Tubo traqueal bien posicionado, árbol traqueo bronquial principal permeable. Como variante anatómica se observa una costilla intra torácica a derecha.

IMPRESIÓN:
Examen sin evidencias de trombo embolismo actual. Fenómenos atelectásicos en ambas bases pulmonares, leve derrame pleural izquierdo. Cardiomegalia.